Descripción de hallazgos:
Árbol traqueo-bronquial principal permeable. No se identifica imágenes de condensación. Pequeño nódulo subsólido de 4 mm en el segmento basal lateral del lóbulo inferior derecho (imagen 168). Linfonodo en la cisura menor de 8 mm (imagen 124). Bronquiectasias y bronquiolectasias por tracción, asociado a algunas opacidades reticulares en el segmento anterior del lóbulo superior izquierdo, estables, con aspecto de cambios actínicos. Leve engrosamiento septal liso, principalmente el pulmón derecho, inespecífico. Opacidad focal en vidrio esmerilado en el segmento basal medial del lóbulo inferior derecho. Superficies pleurales y pericardio sin alteraciones. Corazón de tamaño normal. Grandes vasos mediastínicos sin alteraciones. Como variante anatómica se identifica el nacimiento de la arteria vertebral izquierda directamente del arco aórtico. No se observa linfonodos mediastínicos aumentados de tamaño. Tejido con densidad partes blandas en el mediastino, que se extiende al hilio derecho, determinando leve disminución de calibre de los bronquios, alcanzado un espesor máximo a nivel del arco aórtico de 7 mm, impresiona ya presente en examen previo. Han aparecido áreas de esclerosis en el tercio medial de la clavícula derecha, esternón, quinto y sexto arco costal a derecha, sexto arco costal a izquierda y en todas las vertebras dorsales. No se observa fracturas. Cambios postquirúrgicos mamarios izquierdos. Calcificación puntiforme mamaria derecha. Reservorio en región pectoral derecha, con extremo distal de catéter en vena cava superior.

Impresión diagnóstica:
Múltiples focos de esclerosis en el esqueleto torácico, posiblemente metastásicos. Foco de vidrio esmerilado en el lóbulo inferior derecho, de aspecto inflamatorio. Tejido con densidad partes blandas mediastínico e hiliar derecho, inespecífico. Pequeño nódulo pulmonar derecho, indeterminado.